TOMOGRAFÍA COMPUTADA DE TÓRAX

DESCRIPCIÓN DE HALLAZGOS:
Árbol traqueo-bronquial principal permeable. Pulmones adecuadamente insuflados, sin imágenes de condensación ni nódulos, con bandas atelectásicas subsegmentarias lingular, en lóbulo medio y basal posterior derecho. Leve disminución de volumen global del pulmón derecho. Moderado engrosamiento pleural irregular derecho más evidente en las regiones superiores asociado a leve derrame pleural homogéneo, con densidad de líquido. Corazón de tamaño normal. Grandes vasos mediastínicos de trayecto y calibre normales. El tronco de la arteria pulmonar mide 24mm. No se observan linfonodos mediastínicos aumentados de tamaño. Esqueleto torácico sin lesiones. Incidentalmente se observan al menos cuatro lesiones hepáticas hipodensas de aspecto quístico de hasta 13mm.

IMPRESIÓN:
Engrosamiento pleural irregular y derrame pleural derecho sospechoso de una enfermedad neoplásica. Se sugiere considerar evaluación histológica.